Hallazgos: Árbol tráqueo-bronquial principal permeable. Focos de impactación mucosa en bronquios del segmento anterior del lóbulo medio. No se identifica imágenes de condensación. Pequeño nódulo sólido de 6 mm ubicado en el segmento lingular (imagen 150), de contorno lobulado, bien definido. Superficie pleural y pericardio sin alteraciones. Corazón de tamaño normal. Grandes vasos mediastínicos de calibre y trayecto conservados. No se observa linfonodos mediastínicos ni axilares mayores de 10 mm. Esqueleto torácico sin lesiones traumáticas ni infiltrativas evidentes. Fractura esternal antigua. Masa renal derecha y quistes en el riñón izquierdo.
Impresión diagnóstica: Nódulo pulmonar sólido lingular, de naturaleza indeterminada.